Tomografía computada de tórax
Hallazgos: Tráquea y bronquios principales permeables. No se observa imágenes de condensación. Pequeños nódulos centrolobulillares periféricos en lóbulos superiores, con aspecto de bronquiolitis respiratoria. Nódulo de 5 mm en el segmento lateral del lóbulo medio (imagen 165). Pericardio sin alteraciones. No se observa derrame pleural. Grandes vasos mediastínicos de calibre y trayecto normales. Escasas placas cálcicas en aorta descendente y tronco braquiocefálico. Corazón de tamaño normal. Calcificaciones en arteria coronaria izquierda. No se observa linfonodos mediastínicos mayores de 10 mm. Adenopatías axilares derechas de hasta 14 mm. Esqueleto torácico sin lesiones de aspecto infiltrativo ni destructivo evidentes.
Impresión: Adenopatías axilares derechas. Ateromatosis aorto-coronaria y de vasos supraaórticos. Pequeño nódulo pulmonar del lóbulo medio, de naturaleza indeterminada.